INFORME DE TC DE TÓRAX

HALLAZGOS:
Árbol tráqueo-bronquial principal permeable. Se identifica un compromiso pulmonar difuso, caracterizado por opacidades en vidrio esmerilado y reticulares, bilaterales de distribución parcheada, con septos gruesos asociadas a atenuación en mosaico. Algunas bronquiectasias y bronquiolectasias sin claro gradiente craneocaudal. No se observa panal. Respecto de tomografía previa se observa estabilidad del compromiso pulmonar descrito. No se observa focos de condensación ni nódulos pulmonares de carácter sospechoso. Superficies pleurales y pericardio sin alteraciones. Corazón de tamaño normal, con calcificaciones en vasos coronarios. Arteria pulmonar de calibre conservado, similar a estudio previo. Resto de vasos mediastínicos de trayecto y calibre normales. Linfonodo paraaórtico de 10 mm, sin cambios respecto de estudio previo. Resto de linfonodos de tamaño normal. Esqueleto torácico sin lesiones destructivas.

IMPRESIÓN:
Enfermedad pulmonar difusa fibrosante de patrón no UIP, sin cambios significativos respecto de estudio previo, sugerente de neumonitis por hipersensibilidad crónica. Ateromatosis coronaria.